DESCRIPCIÓN DE HALLAZGOS: Examen técnicamente adecuado, con buena opacificación de la arteria pulmonar y sus ramas. No se observan defectos de llene en el árbol arterial pulmonar compatibles con trombos. Tronco de la arteria pulmonar de 34 mm de diámetro. Cámaras cardiacas con relación VD/VI < 1. Grandes vasos mediastínicos sin alteraciones. No se observan linfonodos mediastínicos aumentados de tamaño. Leve derrame pleural derecho. Sin derrame pleural izquierdo ni derrame pericárdico. Árbol traqueo-bronquial principal permeable. Pulmones disminuidos de volumen, con atelectasias completa del LII, parcial del LID, y subsegmentarias en los restantes lóbulos pulmonares. No se observan nódulos pulmonares mayores de 4 mm. Esqueleto torácico sin lesiones traumáticas ni infiltrativas evidentes. Leve neumomediastino y neumoperitoneo. Enfisema de las partes blandas dorsales y en la pared abdominal anterior.
IMPRESIÓN: Examen sin evidencias de tromboembolismo pulmonar. Atelectasias pulmonares bilaterales que comprometen principalmente los lóbulos inferiores. Leve derrame pleural derecho. Dilatación del tronco de la arteria pulmonar que puede estar en contexto de hipertensión pulmonar. Neumomediastino, neumoperitoneo, y enfisema de las partes blandas que impresionan estar en contexto postquirúrgico reciente.